TC DE TÓRAX
DESCRIPCIÓN DE HALLAZGOS: Vía aérea principal permeable. Pequeño traqueocele lateral posterior izquierdo. Engrosamiento reticular de distribución periférica sin predominio cefalocaudal asociado a algunas bronquiolectasias por tracción, sin panalización. Atenuación en vidrio esmerilado peribroncovascular en parches de predominio en lóbulos inferiores. Pequeño nodulo solido de 4 mm en el LSD (imagen 102). Superficies pleurales y pericardio sin alteraciones. Grandes vasos mediastínicos de trayecto normal. Leve dilatación de la aorta ascendente. Ateromatosis aórtica. Corazón de tamaño conservado. No se observan linfonodos mediastínicos aumentados de tamaño. No se observan lesiones óseas destructivas en el esqueleto torácico. Pequeña hernia hiatal por deslizamiento.
IMPRESIÓN DIAGNÓSTICA: Enfermedad pulmonar difusa con elementos de fibrosis, con patrón indeterminado. Pequeño nodulo indeterminado en LSD. Ateromatosis aórtica. Leve dilatación de la aorta ascendente Hernia hiatal.